TC de tórax
Hallazgos: Árbol traqueo-bronquial principal permeable. No se observa imágenes de condensación ni nódulos sospechosos. No se observa derrame pleural ni pericárdico. Corazón de tamaño normal. Grandes vasos mediastínicos de trayecto y calibre conservados. Ateromatosis cálcica aórtica con extensión hacia los vasos supraaórticos y de las arterias coronarias. No se observan linfonodos mediastínicos aumentados de tamaño. No se observa nódulos pleurales anteriores ni mediastínicos, la imagen extrapulmonar descrita en radiografía previa impresiona estar dada por tejido adiposo del mediastino anterior. Sin lesiones óseas destructivas. Acentuados cambios degenerativos de la articulación manubrio esternal. Disminución difusa de la densidad hepática, compatible con esteatosis. Lesiones nodulares hipodensas renales izquierdas de aspecto quístico.
Impresión: Ateromatosis cálcica aórtica, de los vasos supraaórticos y de las arterias coronarias.